TOMOGRAFÍA COMPUTADA DE TÓRAX

DESCRIPCIÓN DE HALLAZGOS:
Árbol tráqueo-bronquial principal permeable. Calcificaciones parietales de bronquios lobares y segmentarios. Enfermedad pulmonar difusa caracterizada por vidrio esmerilado con parches de menor atenuación (mosaico) y retículo intralobulillar, este ultimo asociado a bronquiolectasias por tracción lo que indica fibrosis. La distribución del compromiso es central y periférica, con discreto predominio de los elementos de fibrosis hacia los lobulos superiores. No se observa panal como elemento predominante No se observa derrame pleural. Algunos linfonodos menores a 10 mm en regiones pretraqueal inferior y uno precarinal de 12 mm. Grandes vasos mediastínicos de trayecto y calibre normal, con múltiples placas calcificadas. Las más notorias en la emergencia del tronco celiaco y arterias renales. Corazón de tamaño en límite normal alto. Calcificación del anillo de la válvula mitral. Calcificaciones de las arterias coronarias. Densas calcificaciones parietales de la vesícula biliar. Deformidad escoliótica de la columna dorsal de convexidad derecha asociada a severos cambios degenerativos.

IMPRESIÓN:
Enfermedad pulmonar difusa con elementos de fibrosis. Por su distribución y la presencia de mosaico, considerar la posibilidad de neumonitis por Hipersensibilidad. No es posible descartar NSIP fibrosa o manifestación atípica de UIP. Ateromatosis calcica aortica y coronaria. Vesicula en porcelana. Cambios degenerativos de la columna dorsal.